TC de tórax

Descripción de hallazgos:
Se obtuvo adecuada opacificación del tronco y las ramas de arteria pulmonar, que se demuestran de calibre normales, permeables, sin evidencia de tromboembolismo. Corazón de tamaño normal sin dilatación de VD. Aorta torácica de calibre conservado. Tráquea, y bronquios principales permeables, opacidades pulmonares multifocales de relleno alveolar, parcheadas, que se distribuyen en ambos campos predominando en lóbulos inferiores. No se observan lesiones pulmonares cavitadas. No hay derrame pleural ni pericárdico. En mediastino se observan ganglios aumentados de tamaño hasta 10 mm en ubicación paratraqueal y subcarinal.

Impresión diagnóstica:
Examen negativo para tromboembolismo pulmonar. Opacidades de relleno alveolar multifocales compatibles con neumonía, adenopatías mediastínicas probablemente reactivas.